INFORME DE TC DE TÓRAX

HALLAZGOS:
Tráquea y bronquios principales de calibre conservado, permeables. Grandes vasos de calibre y trayecto conservado. Ateromatosis cálcica de la aorta. Catéter venoso central con extremo distal en aurícula derecha. Pulmones moderadamente insuflados. Condensación y disminución de volumen en ambos lóbulos inferiores y lóbulo medio. Moderado derrame pleural bilateral. Corazón de tamaño conservado. No se observa derrame pericárdico. Nódulo de 7 mm. en lóbulo tiroídeo izquierdo. No se observan linfonodos mediastínicos, hiliares o parietales aumentados de tamaño.

IMPRESIÓN:
Condensación y disminución de volumen en ambos lóbulos inferiores y lóbulo medio. Moderado derrame pleural bilateral.